INFORME DE TC DE TÓRAX
HALLAZGOS: Dilatación de la aorta ascendente, alcanzando un diámetro de 6,3 cm en el tercio medio, 4,5 cm inmediatamente proximal a la emergencia del tronco arterial braquiocefalico y 3 cm a nivel del anillo. La unión sinotubular no es identificable. Disección de la aorta descendente desde aproximadamente 5 cm de la emergencia de la arteria subclavia izquierda hasta la aorta abdominal proximal. El falso lumen se observa completamente trombosado con algunas calcificaciones en su espesor y alcanza un diámetro maximo de 3,6 cm. El diámetro menor del lumen verdadero se observa a nivel de la aorta descendente distal y alcanza 1,8 cm aproximadamente. El diámetro máximo de la aorta descendente (sumando lumen verdadero y falso) es de aproximadamente 6,5 cm . El tronco celíaco, arteria mesentérica superior y arterias renales emergen del lumen verdadero. La traquea se observa desplazada hacia la derecha por la aorta. Su lumen se observa permeable. Arbol bronquial permeable. Atelectasia compresiva del segmento basal posterior del lobulo inferior izquierdo secundario a la dilatación de la aorta descendente. No se observa enfisema pulmonar. No se observa derrame pleural. No se observa linfonodos mediastínicos aumentados de tamaño. Corazón de tamaño normal. Hernia inguinal indirecta bilateral. Dos nódulos en la glandula SSRR izquierda hipodensos, de 1,8 cm
IMPRESIÓN DIAGNÓSTICA: Aneurisma de la aorta ascendente posiblemente secundario a valvulopatia aortica. Disección aórtica tipo B, con falso lumen completamente trombosado y menor de 4 cm (los que pueden considerarse como criterios de buen pronóstico). Aneurisma de aorta descendente. Nodulos SSRR izquierdos, compatibles con adenomas. Hernia inguinal bilateral.